TC de tórax

Hallazgos:
Extenso derrame pleural derecho con densidad de agua, engrosamiento nodular basal y realce de la pleura parietal, asociado a atelectasia de gran parte del pulmón ipsilateral. Líquido laminar pleural izquierdo. Bandas atelectásicas basales y lingular a izquierda. No se observa nódulos pulmonares mayores de 5 mm ni imágenes de condensación. Corazón de tamaño normal. Leve cantidad líquido pericárdico y realce difuso del pericardio. Grandes vasos mediastínicos de trayecto y calibre normales. Dilatación de una arteria bronquial desde el arco aórtico hacia ambos hilios, mide 2,6 mm Reservorio de quimioterapia en región pectoral izquierda, con el extremo del catéter en vena cava superior. Adenopatías cervicales inferiores, axilares, retropectorales, mediastínicas, en cadenas mamarias internas y retrocrurales bilaterales, así como intercostales inferiores derechas, las de mayor tamaño en la región axilar izquierda de hasta 26 mm, no visibles en estudio previo. Tejido de densidad de partes blandas, parcialmente nodular comprometiendo los planos cutáneo, adiposo subcutáneo y muscular de las regiones pre y paraesternal. Cambios postquirúrgicos de mastectomia derecha. Mama izquierda con áreas de tejido denso, engrosamiento cutáneo y nódulos de hasta 7 mm. Lesiones osteolíticas en el cuerpo vertebral D6 y en los arcos costales anteriores derechos 2, 3 y 4, la segunda fracturada, sin desplazamiento significativo. El resto del esqueleto torácico presenta pequeñas imágenes hipodensas, algunas comprometen la superficie cortical. Fractura antigua en el arco posterior izquierdo D10. Bocio y nódulo tiroideo izquierdo.

Impresión:
Control de Ca de mama, con mastectomía derecha y signos de diseminación metastásica, caracterizada por derrame pleural derecho y engrosamiento pleural, adenopatías multicompartimentales y lesiones óseas. Tejido de densidad de partes blandas en pared torácica anterior. Bocio y nódulo tiroideo izquierdo. Algunos signos tomográficos de pericarditis. Engrosamiento y pequeños nódulos mamarios izquierdos.